Hallazgos:
Árbol tráqueo bronquial principal permeable. No se observa imágenes de condensación. Nódulos de 4 mm en el segmento anterior del lóbulo superior derecho y en el segmento medial del lóbulo medio (imágenes 171 y 252), de naturaleza indeterminada. Superficies pleurales y pericardio sin alteraciones. Corazón de tamaño normal. Calcificaciones en la válvula aórtica. Aumento calibre de la aorta ascendente mide hasta 44 mm la región tubular.. Tronco de la arteria pulmonar de 24 mm de diámetro. No se observa linfonodos mediastínicos aumentados de tamaño. Esqueleto torácico sin lesiones destructivas evidentes. En el cuerpo vertebral de T8, en su aspecto posterior, se observa una calcificación que se proyecta hacia el canal medular, puede corresponder a una protrusión discal calcificada.

Impresión:
Examen sin hallazgos sugerentes de enfermedad neoplásica en el tórax. Dilatación de aorta ascendente. Enfermedad degenerativa valvular aórtica